Informe de TC de tórax
Hallazgos: Árbol traqueo-bronquial principal permeable. Se observa engrosamiento parietal de los bronquios segmentarios bilaterales, algunos con contenido mucoso en su interior, fenómeno más marcado en los bronquios para el segmento anterior, lingular superior y lingular inferior del lóbulo superior izquierdo, con fenómenos atelectásicos subsegmentarios asociados. Condensación atelectásica del lóbulo inferior izquierdo, con imagen aérea postero medial de aproximadamente 35 mm. Pulmón derecho adecuadamente insuflado, sin imágenes de condensación. No se observan nódulos pulmonares mayores a 4 mm. Leve neumotórax izquierdo residual. Tubo de drenaje pleural ingresando por el 5° espacio intercostal izquierdo, con su extremo distal en la región retroesternal. No se observa derrame pleural. Pericardio sin alteraciones. Corazón de tamaño normal. Ateromatosis cálcica coronaria. Grandes vasos mediastínicos de trayecto y calibre normales. Placas de ateroma calcificadas aórticas y en troncos supra aórticos, con extensión a aorta abdominal y ramas renales y esplénica. Adenopatía pretraqueal de 11 mm en su eje menor. Esqueleto torácico sin lesiones traumáticas ni infiltrativas evidentes. Enfisema de partes blandas en el trayecto de inserción del tubo descrito. Vesícula normalmente distendida, con cálculos en su interior de hasta 26 mm. Lesiones focales nodulares renales bilaterales, hipodensas, la mayor de 25 mm en el riñón izquierdo. Ascenso del fondo gástrico al mediastino posterior. Divertículos en segmentos visibles de colon descendente, sin signos de complicación.
Impresión: Control de neumotórax izquierdo, actualmente de leve cuantía, con tubo de drenaje pleural en ubicación para mediastínica izquierda retroesternal. Mínimo engrosamiento parietal bronquial segmentario y subsegmentario bilateral. Atelectasias subsegmentarias en segmentos basales del lóbulo superior izquierdo. Condensación atelctásica basal izquierda. Ateromatosis cálcica coronaria y de la aorta y ramas descritas. Adenopatía mediantinica. Colelitiasis. Probables quistes renales bilaterales. Hernia hiatal. Diverticulosis de colon.